Informe de TC de tórax

Hallazgos:
Traquea y bronquios permeables, de calibre conservado. Parénquima pulmonar de estructura normal, sin focos de condensación ni nódulos sospechosos. Superficies pleurales normales. Grandes vasos del mediastino de calibre normal. Corazón de tamaño normal. No se observan adenopatías hiliares o mediastínicas. No se identifican lesiones óseas.

Impresión diagnóstica:
Examen sin hallazgos sugerentes de diseminación de su enfermedad en el tórax.